TC de tórax

Hallazgos:
Arbol tráqueo bronquial principal permeable. No se observan focos de condensación. En el segmento anterior del lóbulo superior derecho se identifica un pequeño nódulo de 4 mm. (imagen 124). No se identifican otros nódulos. Superficie pleural sin alteraciones. Corazón de tamaño normal. No se observa derrame pericárdico. Grandes vasos mediastínicos de calibre y trayecto normales. Placas de ateroma calcificadas marginales aórticas. No se identifican linfonodos mediastínicos aumentados de tamaño. Se observan clips quirúrgicos en relación a la unión gastroesofágica. Esqueleto torácico sin lesiones traumáticas ni infiltrativas evidentes. En el cuerpo vertebral de T10 se identifica pequeño foco de enostosis.

Impresión diagnóstica:
Pequeño nódulo pulmonar superior derecho, de naturaleza indeterminada. Ateromatosis aórtica.